Tomografía computada de tórax

Antecedentes:
Nódulos pulmonares bilaterales. No se cuenta con tomografía previa.

Descripción de hallazgos:
Vía aérea principal permeable. No se observa focos de condensación. Nódulos pulmonares bilaterales en número mayor de 10, en mayor en el segmento basal lateral del LID de 7,6 mm. Dos imágenes quísticas pulmonares derechas, la mayor de 18 mm en el lóbulo superior, inespecíficas. Tenues densidades reticulares periféricas bilaterales en lóbulos inferiores, LM y língula. No se observa panalización. No se observa derrame pleural. Discreta irregularidad y engrosamiento de la superficie pleural derecha. Grandes vasos mediastínicos de calibre conservado, con calcificaciones parietales aórticas. La aorta descendente se encuentra muy elongada, así como de la AC común izquierda en su origen. Corazón de tamaño conservado. Calcificaciones coronarias. Linfonodos mediastínicos menores de 10 mm. Hernia hiatal por deslizamiento, con ascenso del fondo gástrico al tórax. Acuñamiento del cuerpo vertebral T12. Nódulo sólido mamario izquierdo de 10 mm, inespecífico. Calcificaciones de las partes blandas perihumerales bilaterales.

Impresión:
Nódulos pulmonares bilaterales de naturaleza indeterminada. Escasos cambios fibróticos pulmonares bilaterales. Hernia hiatal por deslizamiento. Acuñamiento de T12. Ateromatosis aortocoronaria.